Tomografía computada de tórax

Descripción de hallazgos:
Vía aérea principal permeable. Leve engrosamiento bronquial bilateral, de predominio central y en los lóbulos inferiores. Tenues opacidades en vidrio esmerilado bilaterales, de distribución central. Focos parcheados en vidrio esmerilado en el lóbulo superior derecho. Atelectasia parcial del lóbulo inferior derecho y bandas atelectásicas en los restantes lóbulos. Engrosamiento septal apical y basal, bilateral. Nódulo sólido de 6 mm en el segmento anterior del lóbulo superior derecho (imagen 108). Derrame pleural bilateral leve , sin signos de loculación. Corazón aumentado de tamaño, con dilatación de la aurícula izquierda. Calcificación parcial del anillo valvular mitral. Leve derrame pericárdico. Ateromatosis coronaria. Grandes vasos mediastínicos permeables y de calibre normal. Ateromatosis aórtica. No se observan linfonodos mayores de 10 mm. Algunos linfonodos mediastínicos e hiliares izquierdos calcificados. No se identifican lesiones óseas de aspecto agresivo. Tiroides aumentada de tamaño.

Impresión diagnóstica:
Signos de congestión pulmonar. Leve derrame pleural bilateral. Cardiomegalia con dilatación de la aurícula izquierda. Leve derrame pericárdico. Lóbulo superior derecho con pequeño nódulo de naturaleza indeterminada, y focos de vidrio esmerilado inespecíficos. Ateromatosis aortocoronaria.